Tomografía computada de tórax
Antecedentes: CA de páncreas.
Hallazgos: Tráquea y bronquios principales permeables. Pequeño tráqueocele posterolateral derecho Estructuras vasculares mediastínicas de trayecto y calibre normales. Escasas placas calcificadas en las paredes aórticas. Corazón de tamaño normal. Calcificaciones en arterias coronaria. Pericardio fino. Banda atelectásica subsegmentarias en el lóbulo medio , língula y lóbulo inferior derecho. No se identifican nódulos pulmonares sospechosos. No se observa derrame pleural.
Impresión diagnóstica: Sin signos de diseminación intratorácica de su enfermedad de base. Ateromatosis aórtica y coronaria